INFORME DE TC DE TÓRAX

DESCRIPCIÓN DE HALLAZGOS:
Árbol tráqueo-bronquial principal permeable. Imagen endoluminal en bronquio segmentario posterior del lóbulo superior derecho, sin cambios. Masa apical en lóbulo superior derecho asociada a imagen de condensación adyacente en segmento anterior, impresiona de menor tamaño que en comparación a examen previo, en este control mide 27 mm ( 31 mm. TC anterior). Múltiples nódulos y masas pulmonares bilaterales, sin variación significativa en su número y tamaño. Engrosamiento septal nodular, sin variación. Disminución de cuantía de derrame pleural izquierdo. Cambios post - pleurodesis. Grandes vasos mediastínicos de trayecto y calibre normal. No se observa linfonodos mediastínicos aumentados de tamaño. Corazón levemente aumentado de tamaño. Múltiples lesiones oseas vertebrales y costales de predominio blasticas, sin cambios.

IMPRESIÓN:
Control de Ca. pulmonar, con menor tamaño de lesión primaria y estabilidad de lesiones secundarias pulmonares y oseas. Signos de linfangitis pulmonar, sin variación. Discreta disminución de derrame pleural izquierdo.